TC de tórax

Hallazgos:
Árbol tráqueo bronquial principal permeable. Pulmones adecuadamente insuflados. No se observan focos de condensación. Pequeño nódulo pulmonar de 3 mm en el segmento posterior del lóbulo superior derecho (imagen 64). Banda atelectásica subsegmentaria en el segmento apical del lóbulo superior derecho y en la base pulmonar izquierda. Superficies pleurales sin alteraciones. Corazón de tamaño normal. Pericardio sin alteraciones. Dilatación del tronco de la arteria pulmonar, mide 31 mm. El resto de los vasos mediastínicos muestran trayecto y calibre conservados. No se identifican linfonodos mediastínicos aumentados de tamaño. Esqueleto torácico sin alteraciones. Pequeña hernia hiatal por deslizamiento.

Impresión:
Leve aumento de calibre del tronco de la arteria pulmonar. Pequeña hernia hiatal por deslizamiento.